TC DE TÓRAX
HALLAZGOS: Árbol traqueo-bronquial principal permeable. Pulmones con focos de condensación atelectásicos bibasales, mayor a izquierda. no se identifican nódulos sospechosos. Moderado derrame pleural bilateral mayor a derecha. Corazón de tamaño normal. Pericardio sin alteraciones. Grandes vasos mediastínicos de trayecto y calibre normales. Adenopatías subcarinales e hiliares de hasta 16 mm. Esqueleto torácico sin lesiones.
IMPRESIÓN: Focos de condensación atelectásicos bibasales asociado a adenopatías mediastínicas, pueden estar en contexto inflamatorio - Infeccioso. Moderado derrame pleural bilateral mayor derecha.